Hallazgos: Estudio limitado parcialmente por artefacto de movimiento respiratorio e hipoinsuflación. Vía aérea central principal permeable, con algunas secreciones en tráquea y bronquio fuente derecho. No identifico focos de condensación ni nódulos pulmonares mayores de 5 mm. Opacidades en el aspecto posterior de ambos campos pulmonares, de aspecto hipoventilatorio. Grandes vasos mediastínicos de calibre normal. Tronco de la arteria pulmonar mide 23 mm. Aorta y vasos supraaórticos elongados. Pericardio fino, sin derrame. Derrame pleural bilateral laminar. Corazón de tamaño normal. Linfonodos mediastínicos menores de 10 mm. Hernia hiatal. Pequeño nódulo tiroideo derecho de 4 mm. Cambios de aspecto edematoso del celular subcutáneo en pared torácica. Colección hacia el aspecto anterior del músculo subescapular en relación a la articulación glenohumeral derecha que mide 48 x 26 mm. Signos de derrame articular glenohumeral derecho, que se dispone hacia el aspecto posterior de la articulación. Se asocian numerosos linfonodos prominentes y algunas pequeñas adenopatías de morfología redondeada en región axilar y retropectoral derechas, menores de 10 mm. También se observan linfonodos prominentes en región axilar y retropectoral izquierda. Secuelas de múltiples fracturas costales bilaterales, muchas de ellas no consolidadas (pseudoartrosis).
Impresión diagnóstica: Colección adyacente a las partes blandas de la articulación glenohumeral derecha, no siendo posible en este estudio determinar si corresponde a la bursa distendida o una colección propiamente tal. Considerar evaluar con ecografía de estimarse necesario. Derrame articular glenohumeral derecho. Derrame pleural laminar bilateral. Fracturas costales bilaterales no consolidadas. Hernia hiatal. Nódulo tiroideo derecho.